Tomografía computada de tórax

Descripción de hallazgos:
Árbol traqueo-bronquial principal permeable. Leve enfisema pulmonar centrolobulillar de predominio en lóbulos superiores. Bandas atelectásicas en lóbulo medio y lóbulos inferiores. No se observan focos de condensación ni nódulos pulmonares. Superficies pleurales y pericardio sin alteraciones. Corazón de tamaño normal. Calcificaciones coronarias y densa calcificación en el anillo mitral. Grandes vasos mediastínicos de trayecto y calibre normales, permeables. No se observan linfonodos mediastínicos aumentados de tamaño. Esqueleto torácico sin lesiones de aspecto agresivo. Leve aumento difuso de tamaño de la glándula tiroides. Muy pequeña hernia hiatal por deslizamiento.

Impresión:
Examen sin evidencia de diseminación torácica. Enfisema pulmonar. Ateromatosis coronaria. Bocio difuso.